TC de tórax

Descripción de hallazgos:
Tráquea y bronquios principales permeables. Se ha reexpandido casi completamente la atelectasia del lóbulo inferior izquierdo, y se han resuelto las opacidades en vidrio esmerilado y los focos de condensación del mismo lóbulo. Tenue retículo y pequeñas condensaciones subpleurales en restantes lóbulos también se observan de menor extensión. No se observan nuevos focos de condensación. Corazón de tamaño normal. Calcificaciones coronarias. Moderado derrame pericárdico de similar cuantía. Grandes vasos mediastínicos de calibre normal. Placas de ateromas calcificadas parietales aórticas y supraaórticas. Adenopatía subaórtica de menor tamaño, mide 10 mm (previo 12 mm). Resto sin cambios significativos.

Impresión diagnóstica:
Reexpansión significativa de la atelectasia del lóbulo inferior izquierdo, con resolución del componente condensante. Derrame pleural laminar izquierdo, de menor cuantía. Moderado derrame pericárdico, de similar cuantía. Menor tamaño de la adenopatía subaórtica. Resto sin cambios significativos que consignar.